TC de tórax

Hallazgos:
Vía aérea principal permeable. No se observa focos de condensación ni nódulos pulmonares mayores de 4 mm. Mínimo enfisema paraseptal en lóbulos superiores. No se observa derrame pleural. Grandes vasos del mediastino permeables y de calibre conservado. Corazón de tamaño normal. Linfonodos mediastínicos de tamaño normal. No se observa adenopatías axilares. Disminución difusa de la densidad hepática compatible con esteatosis. Algunas imágenes hipodensas hepáticas en el LI hasta 11 mm, que pueden corresponder a quistes. Foco esclerótico en el aspecto anterior del cuerpo vertebral T8, inespecífico, de aspecto no agresivo, pudiera estar en el contexto de cambios degenerativos.

Impresión:
Sin evidencia de diseminación secundaria. Mínimo enfisema pulmonar.